TC de tórax

Hallazgos:
Examen con adecuada opacificación de la arteria pulmonar y sus ramas, sin identificarse defectos de llene compatibles con trombos hasta ramas segmentarias. Pulmones hipoinsuflados y artefacto de movimiento respiratorio. Vía aérea principal permeable. No se observan focos de condensación. Engrosamiento septal basal bilateral. Tenues opacidades parcheadas en vidrio esmerilado en ambos pulmones. Atelectasia parcial de los lóbulos superiores e inferiores. Moderado derrame pleural bilateral no loculado, mayor a derecha. Corazón aumentado de tamaño, con dilatación biauricular. Presenta relación VD/VI menor a 1. Ateromatosis coronaria y valvular aórtica. Mínimo derrame pericárdico. Tronco de la arteria pulmonar de 34 mm, asociado a dilatación de sus ramas en cuatro lóbulos. Restantes grandes vasos mediastínicos de calibre normal. Ateromatosis aórtica y de vasos supraaórticos. No se observan linfonodos mayores de 10 mm. No se identifican lesiones óseas de aspecto agresivo. Deformidad de aspecto postraumático de algunas costillas derechas. Espondilosis dorsal multisegmentaria. Tiroides aumentada de tamaño, con masa en el lóbulo derecho que se extiende al mediastino superior, mide 35 x 24 x 37 mm. Divertículos de colon no complicados.

Impresión diagnóstica:
Examen sin evidencia de tromboembolismo pulmonar. Signos de congestión pulmonar. Opacidades en vidrio esmerilado sugerentes de ocupación alveolar. Moderado derrame pleural bilateral no loculado, con atelectasia parcial pasiva de los lóbulos superiores e inferiores. Cardiomegalia, con dilatación biauricular. Mínimo derrame pericárdico. Dilatación de la arteria pulmonar y de sus ramas en cuatro lóbulos, compatibles con hipertensión pulmonar. Ateromatosis aortocoronaria y de vasos supraaórticos.